INFORME DE TC DE TÓRAX
DESCRIPCIÓN DE HALLAZGOS: Árbol traqueo bronquial principal permeable. Pulmones sin focos de condensación. No se observa nódulos pulmonares sospechosos. No se observa derrame pleural. Cisura accesoria del lóbulo medio. Hernia diafragmática derecha en posición paracardíaca derecha, por defecto de aproximadamente de 45 mm de diámetro, con ascenso de parte del hígado al tórax. También se identifica un defecto diafragmático anterior retroesternal con ascenso de tejido adiposo y pequeña asa de colon transverso, el defecto mide aproximadamente 46 mm. Pequeña hernia diafragmática posterior izquierda con contenido adiposo, sin signos de complicación. Pericardio fino. Corazón de tamaño normal. Grandes vasos mediastínicos son de trayecto normal. El tronco de la arteria pulmonar mide 27 mm de diámetro. Linfonodos mediastínicos son de tamaño normal. No se observan lesiones óseas traumáticas ni infiltrativas en esqueleto torácico.
IMPRESIÓN: Hernia diafragmática derecha y hernia diafragmática anterior, según lo descrito.